Descripción de hallazgos:
Árbol traqueo-bronquial principal permeable. Pulmones adecuadamente insuflados, sin imágenes de condensación. Pequeña banda atelectásica basal posterior del LII y algunas opacidades lineares subpleurales, sin cambios significativos. Pequeños nódulos pulmonares bilaterales inespecíficos, que miden hasta 3 mm sin cambios respecto al estudio previo, por ejemplo, el nódulo de 3mm en el LID segmento posterior (imagen 228). Nódulo subpleural LII basal posterior de forma poligonal triangular, compatible con linfonodo. Superficies pleurales y pericardio sin alteraciones. Corazón de tamaño normal. Grandes vasos mediastínicos de trayecto y calibre normales. Leve ateromatosis calcificada de la aorta descendente, que no determina estenosis significativa, sin cambios. Linfonodo paratraqueal derecho de 9 mm en su eje menor, sin cambios. No se aprecian adenopatías mediastínicas. No se observan lesiones óseas destructivas o infiltrativas.

Impresión:
Pequeños nódulos pulmonares bilaterales de aspecto inespecífico, sin cambios respecto a estudio previo. Leve ateromatosis aórtica calcificada, sin cambios.